TC de tórax
Hallazgos: Árbol traqueo-bronquial principal permeable. Ha disminuido significativamente el engrosamiento bronquial del segmento posterior del lóbulo superior derecho, persistiendo leve engrosamiento bronquial y opacidades en vidrio esmerilado peribronquiales. Se ha resuelto los pequeños focos de relleno alveolar del segmento posterior del LSD, no han aparecido nuevos focos de condensación. Persisten las opacidades en vidrio esmerilado asociado a retículo subpleurales de ambos lóbulos inferiores, mayor a derecha, segmento posterior del LSD y en menor en segmento anterior del LSI. Tenue patrón en mosaico de ambos lóbulos inferiores. Atelectasia subsegmentaria basal derecha, sin cambios. No se observa nódulos sospechosos. Superficies pleurales y pericardio sin alteraciones. Corazón de tamaño normal. Grandes vasos mediastínicos de trayecto y calibre normales. Placas de ateroma calcificadas de la aorta. No se observan linfonodos mediastínicos aumentados de tamaño. Esqueleto torácico sin lesiones traumáticas ni infiltrativas evidentes. Reservorio de quimioterapia en plano subcutáneo de la región pectoral derecha, con extremo distal en vena cava superior.
Impresión diagnóstica: Disminución de los cambios inflamatorios bronquiales y parenquimatosos del lóbulo superior derecho. Signos de enfermedad pulmonar intersticial, de leve menor cuantía respecto a examen previo. Ateromatosis aórtica.